Informe de TC de tórax

Hallazgos:
Árbol traqueo-bronquial principal permeable. Nódulo en vidrio esmerilado de 24 mm, en el segmento superior del lóbulo inferior derecho. Nódulo en vidrio esmerilado de 7 mm en el segmento ápico posterior del lóbulo superior izquierdo (imagen 45). Superficies pleurales y pericardio sin alteraciones. Corazón de tamaño normal. Grandes vasos mediastínicos de trayecto y calibre normales. No se observan linfonodos mediastínicos aumentados de tamaño. Lesión lítica de aspecto no agresivo en el cuerpo vertebral de T10.

Impresión:
Nódulos (2) en vidrio esmerilado, el mayor de ellos en el segmento anterior del lóbulo inferior derecho. Se sugiere control en 3 meses.